Tomografía computada de tórax
Hallazgos: Tráquea y bronquios principales permeables. Nódulo ovalado espiculado en el segmento apical del lóbulo superior derecho, de 14 mm. Moderado enfisema pulmonar de distribución paraseptal y centro lobulillar y predominio en lóbulo superiores. No se observa derrame pleural ni pericárdico. En mediastino no se demostró adenopatías. Moderada ateromatosis de la aorta y arteria coronarias. Hay linfonodos aorto pulmonares y paratraqueales de diámetro inferior de 10 mm.
Impresión: Nódulo sospechoso de malignidad en el lóbulo superior derecho, este método no se puede determinar si es primario o secundario. Moderado enfisema. Ateromatosis aorto coronaria.